Hallazgos: Examen limitado por artefacto de movimiento. Árbol tráqueo-bronquial principal permeable. Leve engrosamiento del plano de las cisuras y de algunos septos hacia las bases, lo que puede traducir algún grado de congestión pulmonar. Pulmones poco insuflados, con atelectasias bilaterales subsegmentarias, las más significativas en lóbulo superior izquierdo y ambos lóbulos inferiores, posiblemente asociadas al derrame. Aumento del derrame pleural bilateral, actualmente de leve - moderada cuantía, de densidad líquida y sin signos de loculación. Grandes vasos mediastínicos de trayecto y calibre normal. Vena ácigos dilatada, mide hasta 16 mm. No han aparecido focos de condensación ni nódulos pulmonares. Adenopatía en cadena mamaria interna derecha de 8 mm, sin cambios. Corazón de tamaño normal. Varices periesofágicas, sin cambios. Persisten los cambios de aspecto edematoso de la pared toracoabdominal bilateral.
Impresión diagnóstica: Aumento del derrame pleural bilateral, actualmente de leve a moderada cuantía y asociado a atelectasias bilaterales. Algunos signos de congestión pulmonar. Resto del estudio sin nuevos hallazgos.